TC DE TÓRAX
HALLAZGOS: Tráquea y bronquios principales permeables. No han aparecido nódulos pulmonares sospechosos ni condensaciones. Superficies pleurales sin alteraciones. Corazón de tamaño normal. Pericardio fino. Grandes vasos mediastínicos de trayecto y calibre normal. Persisten defectos de llene bilaterales en la circulación pulmonar y las arterias bronquiales tortuosas y dilatadas, hasta 6 mm a derecha y 5 mm a izquierda. Reservorio de quimioterapia en celular subcutáneo prepectoral derecho con extremo distal del catéter en vena cava superior. No se observan linfonodos mayores de 10 mm. Linfonodo axilar izquierdo con calcificación excéntrica de 6 mm sin cambios. Esqueleto tóracico sin lesiones de aspecto agresivo.
IMPRESIÓN DIAGNÓSTICA: Sin evidencia de diseminación torácica. Signos de tromboembolismo pulmonar crónico.